TC de tórax

Hallazgos:
Artefactos de movimiento que limitan parcialmente la evaluación. Tráquea y bronquios permeables, de calibre normal. Opacidades en vidrio esmerilado parcheadas de predominio periféricas bilaterales, asociadas a bandas atelectásicas. No se observan focos de condensación ni nódulos mayores de 5 mm. Superficies pleurales normales, sin derrame. Aorta torácica y arteria pulmonar de calibre conservado. Corazón de tamaño normal. Linfonodos hiliares y mediastínicos de tamaño normal. No se identifican lesiones óseas.

Impresión:
Hallazgos altamente sugerentes de neumonia covid19.